Informe de TC de tórax
Hallazgos: Examen técnicamente adecuado, con buena opacificación de la arteria pulmonar y sus ramas. No se observan defectos de llene en el árbol arterial pulmonar compatibles con trombos. Tronco de la arteria pulmonar de 19 mm de diámetro. Cámaras cardiacas de tamaño conservado, con relación VD/VI < 1. Grandes vasos mediastínicos de trayecto y calibre conservados. Placas calcificadas parietales marginales de arco aórtico y aorta descendente, así como también en arterias coronarias. No se observan linfonodos mediastínicos aumentados de tamaño. Superficies pleurales y pericardio sin alteraciones. Árbol traqueo-bronquial principal permeable. Mínimo enfisema paraseptal en lobulos superiores. Pulmones adecuadamente insuflados, sin imágenes de condensación . Pequeños nódulos centrolobulillares con patrón de árbol en brote en segmento basal anterior del lóbulo inferior derecho. Nódulo poligonal en la cisura mayor derecha con aspecto de linfonodo. Nódulo calcificado en lóbulo inferior izquierdo de 3 mm. Atelectasias subsegmentarias bibasales. Signos de esternotomía con alambres de cerclaje bien situados. El alambre más craneal presenta discontinuidad en su aspecto lateral izquierdo, con discreta separación de sus cabos. Esqueleto torácico sin lesiones traumáticas ni infiltrativas evidentes.
Impresión: Examen sin evidencias de tromboembolismo pulmonar. Pequeño foco de bronquiolitis en lóbulo inferior derecho. Mínimo enfisema pulmonar. Ateromatosis aórtica y coronaria.